Tomografía computada de tórax

Hallazgos:
Examen técnicamente adecuado, con buena opacificación de la arteria pulmonar y sus ramas. No se observan defectos de llene en el árbol arterial pulmonar compatibles con trombos. Tronco de la arteria pulmonar de 24 mm de diámetro. Cámaras cardíacas de tamaño conservado, con relación VD/VI < 1. Aorta elongada con placa de ateroma predominantemente calcificadas en arco aórtico y aorta descendente. Ateromatosis cálcica de troncos supraaórticos. No se observan linfonodos mediastínicos aumentados de tamaño. No se observa derrame pleural ni pericárdico. Calcificación gruesa de 8 mm en la pleura parietal basal derecha, asociado algunos linfonodos calcificados mediastínicos derechos. Árbol traqueo-bronquial principal permeable. No se observan imágenes de condensación ni nódulos sospechosos. Retículo subpleural y opacidad en vidrio esmerilado en el aspecto posterior de ambos pulmones, de predominio basal, inespecífico. Enfisema centroacinar leve. Hernia hiatal con ascenso de parte del fondo gástrico de tórax. Esqueleto torácico sin lesiones destructivas. Cambios degenerativos multisegmentarios de la columna dorsolumbar.

Impresión diagnóstica:
Examen sin evidencias de tromboembolismo pulmonar. Leve enfisema pulmonar. Placa calcificada pleural asociado algunos linfonodos calcificados mediastínicos, que puede tener contexto de enfermedad pleural secundaria a exposición a asbesto. Retículo subpleural asociado a vidrio esmerilado en el aspecto posterior de ambos hemicampos de predominio basal, inespecífico. Ateromatosis aórtica y de troncos supraaórticos. Hernia hiatal.